Informe de TC de tórax

Hallazgos:
Hiponatremia, baja de peso. No se cuenta con tomografías previas. Hallazgos. Vía aérea principal permeable. No se observa focos de condensación. Nódulo pulmonar sólido de 9 mm en el segmento superior del lóbulo inferior izquierdo, al que convergen a los vasos adyacentes. Tenue vidrio esmerilado difuso bilateral, de distribución homogénea. No se observa derrame pleural ni pericárdico. Grandes vasos mediastínicos de calibre normal. Placas de ateroma hipodensas en el arco aórtico y aorta descendente. Corazón de tamaño normal. Pequeño nódulo sólido mediastínico anterior de 6 mm, que puede corresponder a un linfonodo. Linfonodo retrocrural derecho de 7 mm. Sin lesiones óseas de carácter agresivo.

Impresión diagnóstica:
Nódulo pulmonar del lóbulo inferior izquierdo, de naturaleza indeterminada. Tenue vidrio esmerilado difuso bilateral, que puede ser de origen inflamatorio o traducir enfermedad pulmonar difusa. Ateromatosis aórtica.